Descripción de hallazgos: Tráquea y bronquios principales permeables, de calibre normal. Engrosamiento bronquial basal bilateral y algunas imágenes de impactación mucosa. Enfisema pulmonar predominantemente centrolobulillar en lóbulos superiores y el panacinar y paraseptal en lóbulos inferiores. Bandas lineales de aspecto fibroso. No se observan focos de condensación ni nódulos. No se observa derrame pleural. Leve dilatación de la aorta ascendente, mide 40 mm. El tronco de la arteria pulmonar mide 25 mm. Aorta descendente de calibre conservado, mide 26 mm. Calcificaciones parietales aórticas y de arteria subclavia izquierda, y de arterias coronarias. Corazón de tamaño normal. Pericardio sin alteraciones. No se observa linfonodos mediastínicos, hiliares ni parietales aumentados de tamaño.
Impresión diagnóstica: Enfisema pulmonar moderado a severo. Leve dilatación de aorta ascendente. Ateromatosis calcica aortica y coronaria.